INFORME DE TC DE TÓRAX
HALLAZGOS: Árbol tráqueo-bronquial principal permeable. Grandes vasos mediastínicos de trayecto y calibre normal. Ateromatosis del arco aórtico con una placa no calcificada de 7 mm en la cara inferior. Pulmones sin imágenes de condensación. En ambas bases se observan tenues opacidades subpleurales que desaparecen en prono y corresponden a fenómenos hipoventilatorios. Pequeña banda atelectásica subsegmentaria basal derecha. Nódulo ubicado en el segmento posterior del LSD, de 3 mm. Se observan otros nódulos no mayores de 3 mm. No se observa derrame pleural. No se observa linfonodos mediastínicos aumentados de tamaño. Corazón de tamaño normal.
IMPRESIÓN DIAGNÓSTICA: Nódulo pulmonar derecho de naturaleza indeterminada. Placa ateromatosa de alto riesgo en la cara inferior del arco aortico.